TOMOGRAFÍA COMPUTADA DE TÓRAX

HALLAZGOS:
Grandes vasos mediastínicos de trayecto y calibre normal. Linfoadenopatías de aspecto secundario en mediastino a nivel pre y para traqueal, la mayor de ellas mide 2.5cm. Presentan realce periférico y componente hipodenso central, sugerente de necrosis. Masa sólida, heterogénea, peri traqueal de aspecto linfoadenopático. Disminución del calibre del bronquio principal y para el lóbulo superior izquierdo. Pulmones regularmente insuflados, con imágenes de retracción y dilatación bronquial de aspecto secuela en el tercio superior del campo pulmonar derecho. Disminución de volumen pulmonar izquierdo, no identificando el lóbulo inferior de este lado. Enfisema centro lobulillar difuso. Pequeño nódulo de 5mm en el lóbulo superior derecho y de 4mm en el ápice izquierdo. Nódulo de 6mm en el segmento anterior del lóbulo superior izquierdo. No se observa derrame pleural ni neumotórax. Corazón de tamaño normal, sin derrame pericárdico. Fractura consolidada del quinto arco costal izquierdo. Formaciones quísticas hepáticas. Dilatación de la vía biliar intra y extrahepática.

IMPRESIÓN DIAGNÓSTICA:
Linfoadenopatìas mediastìnicas, masa de aspecto linfoadenopàtico peritraqueal. Hallagos sugerentes de localizaciones secundarias de enfermedad de base.